Antecedentes: Estudio de diseminación.
Descripción de hallazgos: Vía aérea central principal permeable. Leve engrosamiento bronquial. Bronquio traqueal para segmento apical del lóbulo superior derecho, como variante. Identifico focos de condensación. Nódulo en vidrio esmerilado en segmento apicoposterior del lóbulo superior izquierdo de 5 mm (imagen 82) y un nódulo sólido de 5mm en lóbulo superior derecho (imagen 143). Leve enfisema centroacinar de predominio lóbulos superiores y mayor a derecha. Bandas atelectásicas en ambos bases. Corazón de tamaño normal. Pericardio fino, sin derrame. Grandes vasos mediastínicos de calibre normal. No se observa derrame pleural significativo. Adenopatía paratraqueal superior derecha adyacente al tronco arterioso braquiocefálico y otra en cadena mamaria interna izquierda de 11 y 5 mm respectivamente. Esqueleto torácico sin lesiones agresivas evidentes.
Impresión: Nódulos pulmonares, indeterminados. Adenopatías paratraqueal superior derecha y cadena mamaria interna izquierda. Enfisema pulmonar.